TC DE TÓRAX
DESCRIPCIÓN DE HALLAZGOS: La colección del mediastino posterior que se controla presenta leve mayor tamaño, mide 64 x 32 x 73 mm en sus diámetros transverso, anteroposterior y longitudinal, respectivamente (antes 59 x 28 x 70 mm). Impresiona extenderse a la cavidad pleural izquierda en su aspecto más inferior y posterior, donde produce un derrame pleural loculado, de paredes levemente captantes. Se ha instalado drenaje pleural bilateral, con resolución del derrame pleural completo a derecha y casi completo a izquierda (persiste componente loculado ya descrito, que no contacta el drenaje multipropósito). Se ha resuelto el foco de condensación lingular inferior. Han aparecido opacidades en vidrio esmerilado irregulares bibasales, de aspecto residual. Persisten los dos nódulos sólidos del LM, sin cambios (im 84, 100). Persiste leve derrame pericardico, visualizando ahora leve engrosamiento y captación de sus hojas. No se observa adenopatías mediastínicas. Persiste linfonodo paraesofágico superior derecho, sin cambios. Resto sin cambios significativos.
IMPRESIÓN DIAGNÓSTICA: Colección líquida mediastínica periesofágica postero-inferior de leve mayor tamaño. Leve derrame pleural basal izquierdo loculado. Impresiona secundario a extensión pleural de la colección mediastínica. Leve derrame pericárdico, con cambios inflamatorios del pericardio. Pequeños nódulos pulmonares derechos, de naturaleza indeterminada, sin cambios.